Informe de TC de tórax
Descripción de hallazgos: Árbol traqueo-bronquial principal permeable. Pulmones sin imágenes de condensación ni nódulos mayores de 5 mm. Superficies pleurales y pericardio sin alteraciones. Corazón de tamaño normal. Grandes vasos mediastínicos de trayecto y calibre normales. Linfonodo paratraqueal inferior derecho de 11 mm y paracardíaco derecho de 7 milímetros. Lesión infiltrativa mamaria izquierda, mal delimitada, que se acompaña de engrosamiento del plano cutáneo, especialmente la región areolar, asociada a múltiples adenopatías axilares y retropectorales ipsilaterales que miden hasta 22 mm. Múltiples lesiones osteolíticas y escleróticas difusas en el esqueleto torácico, de predominio esternal y vertebral, con leve disminución de altura del cuerpo vertebral T7.
Impresión: Lesión infiltrativa mamaria izquierda de aspecto neoplásico, con adenopatías axilares y retropectorales ipsilaterales y mediastínicas derechas, concordante con antecedentes. Múltiples lesiones óseas sugerentes diseminación metastásica.